Antecedentes clínicos:
CA de ano trataba de 2014

Hallazgos:
Tráquea bronquios permeables. No se observan nódulos pulmonares sospechosos. No se observa foco de condensación. Grandes vasos mediastínicos de trayecto y calibre normales. No se observa linfonodos mediastínicos aumentados de tamaño. Corazón de tamaño normal. Pericardio fino. Tenues opacidades en las bases pulmonares por hipoventilación ( desaparecen en decúbito prono).

Impresión:
Sin evidencia de diseminación intratorácica de su enfermedad de base.